TC de tórax

Hallazgos:
Se logra adecuado contraste a nivel de arteria pulmonar y sus ramas segmentarias. No se identifican defectos de llene endoluminales compatibles con trombos. Arteria pulmonar y sus ramas aumentada de calibre, mide hasta 36 mm de diámetro máximo. La rama derecha alcanza los 25 mm de diámetro máximo. La relación ventrículo derecho - ventrículo izquierdo es menor a 1 y no se observa desviación del tabique interventricular hacia la izquierda. Aorta torácica, troncos arteriales supra aórticos, permeables. Corazón aumentado de tamaño, sin derrame pericardico. Árbol tráqueo-bronquial principal de calibre normal y permeable. Pulmones hipoinsuflados, sin condensación ni nódulos evidentes. Múltiples bronquiectasias por tracción, asociada líneas reticulares y panalización bilateral, con algunas áreas en vidrio esmerilado en relación a lóbulo superior derecho, lo que pudiera corresponder a foco de infección. No hay derrame pleural ni neumotórax. Adenopatías mediastínicas de hasta 11 mm. Múltiples imágenes hipodensas al interior de la vesícula de aproximadamente 3 mm, compatibles con cálculos.

Impresión diagnóstica:
Examen negativo para tromboembolismo pulmonar actual. Enfermedad intersticial tipo UIP, asociado a vidrio esmerilado en lóbulo superior derecho, lo que pudiera corresponder a proceso infeccioso en evolución, correlacionar con antecedentes clínicos. Signos de hipertensión pulmonar, asociado a cardiomegalia. Colelitiasis